TC DE TÓRAX
HALLAZGOS: Árbol tráqueo-bronquial principal permeable. Enfisema centrolobulillar y paraseptal bilateral. Atelectasias subsegmentarias en la língula. Dos nódulos pulmonares sólidos de 4mm en el segmento superior del lóbulo inferior izquierdo y en segmento basal lateral del lóbulo inferior izquierdo, sin variaciones. No se observa derrame pleural. Grandes vasos mediastínicos de trayecto y calibre normales, con placas de ateroma calcificadas parietales aorticas. Adenopatías subcarinal de 23 mm e hiliar izquierda de 11 mm, ambas de centro hipodenso. adenopatias Adenopatias paratraqueal superior derecha, aortopulmonar e hiliar derecha de hasta 7 mm., todas mas pequeñas que en estudio previo. Corazón de tamaño normal. Imágenes escleróticas en los cuerpos vertebrales de T2, T11 y tercer arco costal anterior izquierdo, sin variaciones. Se han hecho mas evidentes imágenes escleróticas en los cuerpos vertebrales T4, T7, T10 y T12. Catéter venoso subclavio derecho, con extremo distal insinuado en vena cava superior.
IMPRESIÓN: Adenopatías mediastínicas e hiliares, algunas estables en tamaño y otras de menor tamaño que en examen previo. Lesiones escleróticas vertebrales y costales de aspecto de implantes secundarios de mayor cuantía que en examen previo. Nódulos pulmonares izquierdos de naturaleza indeterminada, sin variaciones. Enfisema pulmonar. INFORME PACIENTE PROTOCOLO SEGÚN RECIST LESIONES TARGET: Nº Órgano Subsitio Medidas (mm) Previo (mm) 1 mediastino subcarinal 23 26 2 mediastino aortopulmonar 5 15 Sumatoria Total 28 41 LESIONES NO TARGET Nº Órgano Subsitio 1 mediastino paratraqueal superior, hilio derecho Presente Ä 2 pulmon LII Presente Ä 3 pulmon LII Presente Ä 4 hueso vertebra T2 Presente Ä 5 hueso vertebra T11 Presente Ä LESIONES NUEVAS: óseas escleróticas en T4, T7, T10 y T12 (no target).